INFORME DE TC DE TÓRAX

HALLAZGOS:
Vía aérea principal permeable. Pulmones hipoinsuflados, sin imágenes de condensación. Presencia de múltiples opacidades parcheadas en vidrio esmerilado bilaterales y engrosamiento septal liso de predominio en ambas bases. Algunas opacidades nodulares inespecíficas en el LSD. Cardiomegalia con marcada dilatación de ambas aurículas. Aorta torácica de calibre en el límite máximo de la normalidad. Ateromatosis aortocoronaria. Tronco de la arteria pulmonar de 33 mm de diámetro. Marcapasos en el subcutáneo del hemitórax superior izquierdo, con cable de electrodo continuo cuyo extremo distal se sitúa en el VD. No se observan linfonodos mediastínicos aumentados de tamaño. Leve derrame pericárdico y pleural izquierdo. Esqueleto torácico sin lesiones infiltrativas evidentes. Múltiples cambios degenerativos de la columna dorsolumbar, con acuñamiento del cuerpo vertebral L1.

IMPRESIÓN:
Opacidades en vidrio esmerilado bilaterales inespecíficas, pueden corresponder a un cuadro inflamatorio-infeccioso. Signos de edema pulmonar. Cardiomegalia de predominio biauricular. Signos de hipertensión pulmonar. Ateromatosis aortocoronaria. Acuñamiento del cuerpo vertebral de L1 sin cambios